Tomografía computada de tórax

Descripción de hallazgos:
Aumento de volumen cervical izquierdo y aumento de atenuación del tejido adiposo cervical izquierdo, sin extravasación de medio de contraste en fase arterial. Pequeño trombo periférico en el tronco braquiocefálico izquierdo, no oclusivo. Enfisema de la grasa retro esternal y de la grasa pericardica anterior, posiblemente en relación a tubo de drenaje que ingresa sub xifoideo, con extremo insinuado en la ventana aorto pumonar. Árbol traqueo-bronquial principal permeable, con tubo endotraqueal a 38 mm de la carina. Atelectasias bibasales y bandas atelectasicas subsegmentarias. Leve a moderado derrame pleural bilateral. Corazón de tamaño normal. Grandes vasos mediastínicos de trayecto y calibre normales. Placas de ateroma calcificadas en arco aórtico y vasos supra aórticos. Adenopatías subcarinales de hasta 10 mm. Esqueleto torácico sin lesiones. Sonda enteral con extremo en estomago. Dos catéteres venosos central derechos con extremos insinuados en aurícula derecha.

Impresión diagnóstica:
Sangramiento cervical izquierdo extendido en superficie, sin signos de sangrado arterial activo. Pequeño trombo periférico en el tronco braquiocefálico izquierdo. Leve a moderado derrame pleural bilateral. Atelectasias bibasales. Adenopatías subcarinales inespecíficas. Drenaje mediastínico subxifoideo, con extremo en ventana aorto pulmonar. Ateromatosis cálcica aortica y de vasos supra aórticos.